INFORME DE TC DE TÓRAX

HALLAZGOS:
El estudio demuestra en comparación al estudio previo hay significativa disminución del grosor parietal de ambas arterias carótidas, y el arco aórtico, leve estenosis de las carótidas comunes proximales, con adecuada permeabilidad y grosor parietal normal de ambas arterias subclavias y trayecto proximal de la vertebrales. Arterias mamarias internas prominentes, permeables. La aorta descendente torácica ha disminuido su espesor en forma significativa, pero persiste una estenosis, con diámetro mínimo de solo 4 mm en la aorta torácica descendente distal. , lo que se asociada a colaterales arteriales por la pared torácica, y ambas mamarias internas - Epigástricas, lo que es compatible con un gradiente significativo a este nivel. Corazón de tamaño normal. No observo dilataciones aneurismáticas. No hay derrame pleural ni pericárdico. Tráquea y bronquios centrales permeables, pulmones regularmente insuflados.

IMPRESIÓN DIAGNÓSTICA:
Control de vasculitis de grandes vasos, que respecto a control previo muestra una disminución significativa de los cambios inflamatorios de la pared vascular, sin nuevos segmentos comprometidos. Persiste estenosis significativa de la aorta torácica descendente distal, con colaterales arteriales, lo que indica fisiología tipo coartación aórtica. Leve estenosis bicarotídea proximal.